TC DE TÓRAX
HALLAZGOS: Árbol traqueo-bronquial principal permeable. No identifico imágenes de condensación ni nódulos sospechosos. Leve engrosamiento septal difuso mayor a derecha y engrosamiento peribroncovascular. Bandas atelectásicas subsegmentarias bilaterales, en lóbulo superior derecho se aprecia una de aspecto cicatricial. Leve a moderado derrame pleural izquierdo, asociado a atelectasias pasivas. Leve derrame pericárdico. Cardiomegalia global. Ateromatosis coronaria. Tronco de la arteria pulmonar mide 36 mm. Resto de grandes vasos mediastínicos de trayecto y calibre normales. Ateromatosis aórtica. No se observan linfonodos mediastínicos aumentados de tamaño. Esqueleto torácico sin lesiones. En los segmentos visibles del abdomen se identifica moderada ascitis.
IMPRESIÓN: Engrosamiento septal y peribroncovascular, que pudiera estar en contexto de congestión pulmonar. Leve a moderado derrame pleural izquierdo. Cardiomegalia global. Leve derrame pericárdico. Dilatación del tronco de la arteria pulmonar. Ateromatosis aortocoronaria. Moderada ascitis.